TC de tórax
Hallazgos: Tráquea y bronquios fuentes permeables. Engrosamiento difuso de las paredes bronquiales. Atelectasia - Condensación del segmento lateral del lóbulo medio. Atelectasia subsegmentaria lingular inferior. Micronódulos en vidrio esmerilado de distribución peribronquial con predominio en lóbulos superiores y segmentos basales anterior y medial del lóbulo inferior derecho. Algunos focos redondeados en vidrio esmerilado en segmentos basales de ambos lóbulos inferiores y en el lóbulo superior izquierdo. No se identifica derrame pleural ni neumotórax. Adenopatía paratraqueal derecha inferior de 12 mm. Corazón de tamaño normal. Sin derrame pericárdico. Grandes vasos mediastínicos de tamaño normal. Esqueleto torácico sin lesiones traumáticas recientes ni destructivas.
Impresión diagnóstica: Signos de bronquiolitis de probable origen inflamatorio infeccioso. Atelectasia - Condensación del segmento lateral del lóbulo medio. Hallazgos descritos son atípicos para neumonía por covid. Adenopatía mediastínica.